HALLAZGOS: Situs solitus bronquial, visceral y arterial. Ventrículo único funcional. Cambios quirúrgicos de Glenn. La anastomosis entre la vena cava superior y la confluencia de las arterias pulmonares es amplia. La arteria pulmonar derecha mide 7 x 6,5 mm y la arteria pulmonar izquierda mide 12 x 4 mm en las zonas de menor calibre. El punto de menor calibre de la arteria pulmonar izquierda está en relación con el mayor diámetro de la aorta ascendente. El drenaje venoso pulmonar es normal. CIA amplia. La aorta nace del ventrículo único, presenta marcada dilatación de la raíz y, especialmente, de la aorta ascendente proximal, alcanzando un diámetro máximo de 40 x 37 mm. A nivel del plano valvular, la raíz aórtica mide 23 mm. La válvula aórtica impresiona bicúspide. Se observa una disminución brusca de calibre aórtica a nivel del istmo, con un diámetro mínimo de 13 mm. La aorta descendente se encuentra permeable, mide 10 x 10 mm. Los troncos supraaórticos se encuentran permeables, de configuración habitual. El origen de las arterias coronarias es difícil de evaluar debido a artefacto de movimiento cardíaco, sin embargo, impresiona existir una coronaria única que nace en el aspecto anterolateral izquierdo de la raíz aórtica. Colaterales sistémico - pulmonares desde el arco aórtico proximal, aorta descendente proximal y aparentemente desde la arteria frénica derecha, que se dirigen a ambos hilios pulmonares, principalmente al derecho, la mayor de 3,5 mm. No se observa derrame pericárdico ni trombos intracavitarios. Vena cava inferior evaluable en su segmento intrahepático, drena en la cámara auricular derecha. Vía aérea principal permeable. No se observa condensaciones ni derrame pleural. Alambres de esternotomía continuos.
IMPRESIÓN: Ventrículo único funcional con hipoplasia - estenosis de arterias pulmonares, mayor a izquierda y pequeñas colaterales sistémico - pulmonares, según lo descrito. Aneurisma de la raíz aórtica - aorta ascendente.